Informe de TC de tórax

Hallazgos:
Tubo endotraqueal en posición baja, con su extremo en el bronquio fuente derecho. Condensación atelectásica del pulmón izquierdo. Atelectasias subsegmentarias en el LSD. Superficies pleurales y pericardio sin alteraciones. Marcado crecimiento de cavidades cardiacas derechas, con reflujo de medio de contraste a la vena cava inferior y venas hepáticas. Tronco de la arteria pulmonar de 29 mm de diámetro. Ateromatosis cálcica aórtica y de arterias coronarias. No se observan linfonodos mediastínicos aumentados de tamaño.

Impresión:
Intubación monobronquial derecha. Condensación atelectásica del pulmón izquierdo. Atelectasias subsegmentarias en el LSD. Marcado crecimiento de cavidades cardiacas derechas. Ateromatosis cálcica aórtica y de arterias coronarias.